Tomografía computada de tórax
Hallazgos: Árbol tráqueo-bronquial principal de calibre normal y permeable. Pulmones con atelectasias bibasales, asociadas a leve derrame pleural bilateral. No se identifican imágenes de condensación ni nódulos. No se observa neumotórax. Aorta torácica, troncos arteriales supra aorticos y arteria pulmonar de calibre normales y permeables. Se observa pequeña burbuja aérea en vena subclavia derecha. Corazón de tamaño normal, sin derrame pericardico. No se observa linfonodos mediastínicos mayores a 10 mm. Enfisema de partes blandas infraclaviculares izquierdas. Fracturas del 3° y 4° arcos costales derechos, este último con cabalgamiento de los segmentos.
Impresión: Derrame pleural bilateral leve. Fracturas del 3° y 4° arco costal derecho. Leve enfisema de partes blandas.